Informe de TC de tórax
Hallazgos: Tráquea y bronquios principales permeables, de calibre normal. Pulmones adecuadamente insuflados. Pequeños nódulos sólidos peribroncovasculares de hasta 5 mm en segmentos basales del lóbulo inferior izquierdo (Ej. Imagen 279). Leve enfisema paraseptal superior. Sin condensación, derrame pleural ni neumotórax. No se observa linfonodos mediastínicos mayores de 10 mm. Corazón de tamaño normal. Sin derrame pericárdico. Grandes vasos mediastínicos de trayecto y calibre normal. Placas parietales calcificadas en aorta. Esqueleto torácico sin lesiones infiltrativas ni traumáticas evidentes. Cambios degenerativos de columna vertebral. Incidentalmente se identifica un divertículo duodenal.
Impresión: Leve enfisema Ateromatosis aórtica.